TC de tórax
Hallazgos: Árbol traqueo-bronquial principal permeable. Áreas de vidrio esmerilado periféricas en las porciones de declive de ambos pulmones sugerentes de fenómenos de hipoinsuflación. Superficies pleurales y pericardio sin alteraciones. Corazón de tamaño normal. Grandes vasos mediastínicos de trayecto y calibre normales. No se observan linfonodos mediastínicos aumentados de tamaño. Esqueleto torácico sin lesiones.
Impresión: Examen sin evidencias de lesiones traumáticas.